TC de tórax

Hallazgos:
Tráquea y bronquios permeables, de calibre conservado. Parénquima pulmonar de estructura normal, sin focos de condensación ni nódulos sospechosos. Imágenes de enfisema centroacinar. Superficies pleurales normales, sin derrame. Grandes vasos de trayecto y calibre conservado. Placas de calcio en la pared aórtica y en arterias coronarias. Corazón de tamaño normal. Pericardio sin alteraciones. Linfonodos hiliares y mediastínicos de tamaño normal. Glándula tiroides levemente aumentada de tamaño.

Impresión:
Enfisema pulmonar. Aterosclerosis aórtica y coronaria.